Tomografía computada de tórax
Descripción de hallazgos: Tráquea y bronquios permeables, de calibre conservado. No se observan focos de condensación o nódulos sospechosos. Los pequeños nódulos descritos previamente, de morfología poligonal y con aspecto de linfonodos intrapulmonares, no presentan cambios. Superficies pleurales y pericardio sin alteraciones. Grandes vasos mediastínicos de calibre y trayecto conservados. Aorta torácica ascendente de 38 mm, con placas ateromatosas parietales en el cayado y aorta descendente. Reservorio de quimioterapia región pectoral derecha con extremo distal del catéter en vena cava superior. Corazón de tamaño normal. Calcificaciones en vasos coronarios, con ¿stent en DA?. No se observan adenopatías hiliares ni mediastínicas. Esqueleto torácico sin lesiones destructivas o infiltrativas evidentes.
Impresión: Examen sin hallazgos sugerentes de diseminación en el tórax. Ateromatosis aortocoronaria.